TC DE TÓRAX
HALLAZGOS: No se observa defectos de llene en el árbol arterial pulmonar compatibles con trombos. Aumento de calibre del tronco de la arteria pulmonar, mide de 37 mm de diámetro, sin cambios significativos. Cardiomegalia, con relación VD/VI mayor a 1, sin cambios. Leve derrame pericárdico, menor que en examen previo. Marcapaso bicameral en pared torácica izquierda, con electrodos en aurícula y ventrículo derechos. Resto de grandes vasos mediastínicos sin alteraciones. Adenopatías mediastínicas e hiliares bilaterales, las de mayor tamaño paratraqueal derecha de 26 mm y subaortica de 23 mm. Adenopatías supraclaviculares izquierdas, de hasta 16 mm, de similar tamaño. Moderado derrame pleural derecho, sin cambios significativos. Tráquea y bronquios fuentes permeables, persiste engrosamiento peribroncovascular bilateral, de predominio derecho. Condensación y atelectasia casi completa del LM. Condensación y atelectasia del LID, menor que en examen previo. Engrosamiento septal liso y del intersticio axial difuso con áreas parcheadas de vidrio esmerilado en los segmentos ventilados del pulmón derecho, de predominio en lóbulo superior. Moderado engrosamiento intersticial de predominio axial en el lóbulo inferior izquierdo. Enfisema centrolobulillar, sin cambios. Nódulo sólido de 8 mm en el segmento superior del LID (imagen 164), de menor tamaño que en examen previo. Cambios degenerativos en columna dorsal, sin lesiones destructivas evidentes. Hígado de forma, tamaño y densidad conservados. En el segmento III se observa una lesión hipodensa. En el segmento VIII se identifica un quiste de aspecto simple de 7 mm. Masa suprarrenal derecha de 41 mm de densidad heterogénea con áreas de densidad de partes blandas y áreas de densidad adiposa y pequeñas calcificaciones puntiformes y regulares.
IMPRESIÓN: Examen sin evidencias de tromboembolismo pulmonar. Hallazgos compatibles con linfangitis carcinomatosa, de predominio derecho, asociado a adenopatías mediastínicas, hiliares y supraclaviculares, de similar magnitud respecto a examen previo. Signos de hipertensión pulmonar, sin cambios. Leve derrame pericárdico, menor que en examen previo. Derrame pleural derecho, sin cambios significativos. Condensación y atelectasia casi completa del LM. Condensación y atelectasia del LID, menor que en examen previo. Nódulo pulmonar derecho de menor tamaño que en examen previo. Masa hepática izquierda. Masa suprarrenal derecha compatible con mielolipoma.